DESCRIPCIÓN DE HALLAZGOS: Árbol traqueo-bronquial principal permeable. Divertículo laríngeo derecho. Áreas parcheadas bilaterales de vidrio esmerilado que comprometen todos los lóbulos pulmonares, asociadas a focos de condensación bibasales. No se observa derrame pleural ni neumotórax. Grandes vasos mediastínicos de trayecto y calibre normales. Corazón de tamaño normal, no se observa derrame pericardico No se observan linfonodos mediastínicos aumentados de tamaño. No se observan lesiones óseas traumáticas ni destructivas. En cortes de abdomen se observan cálculos renales bilaterales y un cálculo de 4,8 mm en el tercio proximal del uréter izquierdo que determina leve hidroureteronefrosis. Clips quirúrgicos en lecho vesicular.
IMPRESIÓN: Hallazgos pulmonares altamente sugerentes de neumonía por COVID-19. Nefrolitiasis bilateral y ureterolitiasis izquierda que determina leve hidroureteronefrosis ipsilateral.